TOMOGRAFÍA COMPUTADA DE TÓRAX
HALLAZGOS: Árbol traqueobronquial principal permeable, con escasas secreciones traqueales y leve engrosamiento difuso de la pared bronquial, especialmente en las bases. Bandas atelectásicas bibasales, mayores a derecha. No se identifican imágenes de condensación ni nódulos sospechosos. Leve engrosamiento septal liso bibasal, algo mayor a derecha. Líquido pleural laminar bilateral. Corazón de tamaño normal. Grandes vasos mediastínicos de calibre normal. No se observan linfonodos mediastínicos aumentados de tamaño. Esqueleto torácico sin lesiones agresivas.
IMPRESIÓN: Leve patrón intersticial pulmonar bilateral, posiblemente congestivo.